ANTECEDENTES CLÍNICOS: Cáncer gástrico subcardial.
DESCRIPCIÓN DE HALLAZGOS: Vía aérea principal permeable. Bronquiectasia cilíndrica aislada en el segmento apical del lóbulo superior derecho. No se observa focos de condensación. Pequeños nódulos pulmonares sólidos bilaterales de distribución aleatoria (al menos 12) de 3 y 4 mm. Superficie pleural lisa, sin derrame. Imágenes aisladas enfisema centrolobulillar. Grandes vasos mediastínicos permeables y de calibre conservado. Placas de ateroma parcialmente calcificadas aórticas. Corazón de tamaño normal, sin derrame. Extensas calcificaciones en el plano valvular aórtico. Linfonodos mediastínicos menores de 10 mm. Leve engrosamiento parietal concéntrico del esófago distal, que se extiende la región subcardial, concordante con diagnóstico de referencia. Esqueleto torácico sin lesiones destructivas.
IMPRESIÓN: Pequeños nódulos pulmonares bilaterales de naturaleza indeterminada. Ateromatosis aórtica.